Informe de TC de tórax
Descripción de hallazgos: Árbol traqueo-bronquial principal permeable. No se identifican focos de condensación ni nódulos sospechosos. Pleura y pericardio sin alteraciones. Corazón de tamaño normal. Grandes vasos mediastínicos y supraaórticos de calibre y trayecto normal. Mínima ateromatosis aórtica y subclavia izquierda. No se observan linfonodos mediatínicos ni hiliares aumentados de tamaño. Nódulos tiroideos, sin cambios. Hernia diafragmática posterior izquierda con contenido adiposo, sin cambios. Esqueleto torácico visible sin lesiones de aspecto agresivo.
Impresión: Sin evidencias de diseminación intratorácica.